TC de tórax
Descripción de hallazgos: Examen técnicamente adecuado, con buena opacificación de la arteria pulmonar y sus ramas. No se observan defectos de llene en el árbol arterial pulmonar compatibles con trombos. Tronco de la arteria pulmonar de 25 mm de diámetro. Cámaras cardiacas de tamaño conservado, con relación VD/VI < 1. Calcificaciones en arterias coronarias y válvula aórtica. Grandes vasos mediastínicos de calibre y trayecto conservados. Ateromatosis aortocoronaria. No se observan linfonodos mediastínicos aumentados de tamaño. Pericardio sin alteraciones. No se identifica derrame pleural. Árbol traqueo-bronquial principal permeable. No se observan imágenes de condensación ni nódulos pulmonares sospechosos mayores de 6 mm. Signos de enfisema centrolobulillar, mas acentuado en los lóbulos superiores. Atelectasias subsegmentarias bibasales mayores a izquierda. Hernia diafragmática posterior izquierda, con contenido de parte del riñón ipsilateral y tejido adiposo, sin signos de complicación. Esqueleto torácico sin lesiones infiltrativas evidentes.
Impresión: Examen sin evidencias de tromboembolismo pulmonar. Enfisema centrolobulillar Hernia diafragmática posterior izquierda, conteniendo parte del riñón ipsilateral y tejido adiposo, sin signos de complicación. Ateromatosis aortocoronaria.